DESCRIPCIÓN DE HALLAZGOS: Examen con adecuada opacificación de la arteria pulmonar y sus ramas. No se observan defectos de llene en el árbol arterial pulmonar compatibles con trombos. Tronco de la arteria pulmonar de 33 mm de diámetro. Cámaras cardiacas de tamaño aumentado en forma global, con relación VD/VI < 1. Dilatación del tronco de la raíz de la aorta y aorta ascendente, hasta 46 mm. Placas de ateromas calcificadas en arterias coronarias y aorta. No se observan linfonodos mediastínicos aumentados de tamaño. Moderado a severo derrame pleural bilateral. Pericardio sin alteraciones. Árbol traqueo-bronquial principal permeable. Atelectasias pasivas subsegmentarias en ambos lóbulos inferiores y lóbulo medio. Opacidades en vidrio esmerilado en ambos lóbulos superiores, de predominio a derecha y de distribución peribroncovascular. Esqueleto torácico sin lesiones infiltrativas.
IMPRESIÓN DIAGNÓSTICA: Examen sin evidencias de tromboembolismo pulmonar. Moderado-severo derrame pleural bilateral. Opacidades en vidrio esmerilado en ambos lóbulos superiores. Pueden corresponder a un proceso inflamatorio-infeccioso. Cardiomegalia global. Dilatación de la raíz de la aorta. Ateromatosis aorto-coronaria.